TC de tórax
Antecedentes clínicos: Observación tromboembolismo pulmonar.
Hallazgos: Se obtiene adecuada opacificación de la arteria pulmonar y sus ramas principales, no identificando defectos de llene sugerentes de tromboembolismo pulmonar. Corazón de tamaño normal, con adecuada relación de las cámaras ventriculares. Tronco de la arteria pulmonar de calibre normal, mide 26 mm. Aorta torácica de calibre normal en todos sus segmentos, sin alteraciones parietales significativas. Vía aérea central principal permeable. Discreto engrosamiento de algunos bronquios segmentarios, algo mayor en lóbulo inferior derecho No se identifican focos de condensación ni nódulos sospechosos. Nódulo de 4mm adyacente a la cisura mayor derecha en lóbulo inferior, con aspecto de un linfonodo intrapulmonar. Linfonodos del mediastino menores de 10 mm. Adenopatías axilares bilaterales, las mayores a derecha de 13 mm y otra a izquierda 17 mm en su eje axial menor. Lesión esclerótica en el 5ª arco costal anterolateral derecho, de aspecto agresivo. Resto del esqueleto torácico sin lesiones de aspecto destructivo.
Impresión diagnóstica: Estudio sin evidencias de tromboembolismo pulmonar. Adenopatías axilares bilaterales, inespecíficas.